Tomografía computada de tórax
Hallazgos: Artefacto de movimiento. Vía aérea principal permeable. No se observa imágenes de condensación. Nódulo calcificado de 2 mm. en segmento basal lateral del lóbulo inferior derecho y otro de 4 mm en el lóbulo inferior izquierdo, benignos. Atelectasias subsegmentarias en lóbulo medio y lóbulo inferior izquierdo. No se observa derrame pleural. Grandes vasos mediastínicos de calibre conservado. Elongación de troncos supra aórticos. Corazón de tamaño conservado. Prótesis valvulares mitral y aórtica. No se observa linfonodos mediastínicos mayores de 10 mm. Suturas metálicas de esternotomía continuas. Nódulos hipodensos tiroideos bilaterales, a derecha con pequeñas calcificaciones.
Impresión: Pequeños nódulos pulmonares calcificados benignos. Nódulos tiroideos bilaterales.